Hallazgos: Cámaras cardíacas de tamaño normal, con adecuada concordancia auriculoventricular. Venas cava superior e inferior drenan normalmente a la aurícula derecha. El septo interauricular impresiona indemne en este estudio no dirigido. Se observan cuatro venas pulmonares permeables, sin estenosis focales y que drenan a la aurícula izquierda. No identifico drenajes venosos anómalos. Tronco de la arteria pulmonar de calibre normal. No identifico defectos de llene en el árbol arterial principal, sugerentes de trombos. Aorta torácica de calibre normal en todos sus segmentos, presenta un calibre máximo de 29 mm en la aorta ascendente y leve ateromatosis calcificada. Se observan al menos dos pequeñas arterias bronquiales que nacen desde el arco aórtico y de trayecto tortuoso, aunque con calibres menores de 2 mm. Troncos vasculares supraaórticos de origen convencional y permeables. Normal origen de los vasos coronarios, con algunas calcificaciones. Vía aérea central permeable. No se identifica imágenes de condensación, derrame pleural ni pericárdico Se ha resuelto el nódulo en vidrio esmerilado del segmento posterior del lóbulo superior derecho. Linfonodos mediastínicos y esqueleto torácico sin cambios. Varices periesofágicas.
Impresión diagnóstica: Ateromatosis calcificada aórtica y de vasos coronarios. Pequeñas arterias bronquiales que nacen desde el arco aórtico. Resto del estudio sin cambios con